Tomografía computada de tórax

Hallazgos:
Árbol traqueo-bronquial principal permeable. Persisten los elementos de fibrosis de predominio en lóbulos inferiores descritos en examen previo, asociados a engrosamiento septal y focos de relleno alveolar peribroncovasculares bilaterales, sin variaciones significativas. No se observa derrame pleural. Superficie pericárdica sin alteraciones. Corazón de tamaño normal. Grandes vasos mediastínicos de trayecto y calibre normales, ateromatosis aórtica. Defectos de llene hipodensos y leve dilatación de algunas ramas arteriales para el segmento basal lateral del LID, compatibles con trombos de aspecto agudo. Adenopatías mediastínicas e hiliares de leve menor tamaño, a modo de ejemplo, una de las adenopatías paratraqueales inferiores derechas mide 7 mm (previamente 10 mm). Esqueleto torácico sin lesiones. Imagen lítica de 7 mm en el cuerpo vertebral de C6, sin cambios. Reservorio de quimioterapia en hemitórax derecho, con catéter con extremo distal en vena cava superior.

Impresión:
Signos de tromboembolismo pulmonar de ramas segmentarias derechas de aspecto agudo. Enfermedad pulmonar difusa con elementos de fibrosis, engrosamiento septal y focos de relleno alveolar bilaterales, sin cambios significativos. Adenopatías hiliares y mediastínicas de leve menor tamaño. Ateromatosis aórtica.